TC de tórax

Antecedentes:
Sepsis de foco no precisado.

Hallazgos:
Vía aérea principal permeable. Tubo traqueal con extremo distal en posición baja, a 11 mm de la carina. Atelectasia parcial de los lóbulos inferiores, mayor a izquierda. Engrosamiento septal liso bilateral y del intersticio axial. No se observa nódulos de aspecto sospechoso. No se observa derrame pleural. Grandes vasos mediastínicos permeables y de calibre conservado. Corazón de tamaño normal. Calcificaciones coronarias. No se observa derrame pericárdico. No se observa adenopatías mediastínicas. Aumento de densidad del tejido adiposo del mediastino superior, inespecífico, puede corresponder a edema. Catéteres yugulares bilaterales con extremos en vena cava superior. Tiroides heterogénea, aumentada de tamaño. Esqueleto torácico sin lesiones infiltrativas. Pequeña costilla cervical derecha, como variante anatómica.

Impresión:
Signos de edema pulmonar. Atelectasias bibasales. Tubo traqueal en posición baja.